INFORME DE TC DE TÓRAX
DESCRIPCIÓN DE HALLAZGOS: Aorta de calibre y trayecto conservados en todos sus segmentos, con pequeñas placas ateromatosas calcificadas. Alcanza un calibre máximo de 29 mm a nivel de la aorta ascendente. No se identifican arterias bronquiales dilatadas. Tronco arterial pulmonar mide 25 mm. Se observan defectos de llene en las ramas arteriales pulmonares para los segmentos basales posterior y anterior del lóbulo inferior derecho, no presentes en estudio previo. Relación VD - AD derecha mayor de 1. Masa pulmonar derecha de leve mayor tamaño, mide 95 x 76 x 56 mm. En el control actual se aprecia mayor compromiso infiltrativo del lóbulo superior izquierdo, de predominio en el segmento apicoposterior. Además existe invasión de la superficie y cavidad pleural adyacente, destrucción los arcos posteriores de la 2° a la 5° costillas ipsilaterales y erosión del aspecto lateral izquierdo de los cuerpos vertebrales T2-T5 y de sus respectivas apófisis transversas. Esta lesión impresiona insinuarse hacia el espacio epidural a través del neuroforamen de T5. Tráquea y bronquios principales izquierdos permeables. Escasas secreciones en tráquea y bronquio fuente izquierdo. Masa-conglomerado de adenopatías hiliar izquierda que muestra compromiso endobronquial insinuándose hasta el bronquio fuente izquierdio, determinando atelectasia casi total de la língula y del lóbulo inferior derecho. Engrosamientos nodulares focales pleurales izquierdos. Significativo aumento del derrame pleural ipsilateral, actualmente de moderada a severa cuantía. Nódulos pulmonares sólidos derechos, sin cambios de tamaño significativo. Grandes vasos mediastínicos permeables, con leve compresión de la arteria pulmonar izquierda por la masa hiliar ipsilateral. Corazón de tamaño normal, con leve cantidad de líquido pericárdico, sin cambios significativos. Adenopatías paratraqueales, las de mayor tamaño paratraqueal derecha de 11 mm y subcarinal de 17mm. Resto del estudio sin cambios significativos.
IMPRESIÓN DIAGNÓSTICA: Signos de tromboembolismo pulmonar segmentario en lóbulo inferior derecho de aspecto reciente, sin signos de sobrecarga ventricular. Extenso compromiso pulmonar e hiliar izquierdos de aspecto neoplásico, con invasión de la pared posterior y del esqueleto axial torácico ipsilateral. Derrame pleural izquierdo de significativa mayor cuantía, actualmente de moderado a severo. Nódulos pulmonares derechos, sin cambios significativos. Ateromatosis aórtica.